INFORME DE TC DE TÓRAX
HALLAZGOS: Árbol traqueo-bronquial principal permeable. Ascenso diafragmático derecho. No se observan focos de condensación. Opacidades reticulares bilaterales de predominio periférico sin gradiente craneocaudal, asociado a algunas bronquiolectasias por tracción, sin cambios. No se observa panalización. Focos de vidrio esmerilado bilaterales de menor magnitud respecto a estudio previo. No se observan nódulos de aspecto sospechoso. Superficies pleurales y pericardio sin alteraciones. Corazón de tamaño normal. No se observan signos de sobrecarga derecha, con una relación VD/VI menor a 1. El tronco de la arteria pulmonar mide 32 mm. El resto de los grandes vasos mediastínicos de calibre y trayectos normales. Placas de ateroma mixtas aórticas. No se observan linfonodos mediastínicos mayores de 10 mm, sin embargo, se observa dos linfonodos prevasculares derechos de 5 mm (imágenes 40 y 64, SE1), que previamente medían 3 mm. Esqueleto tóracico sin lesiones de aspecto agresivo. Reservorio subcutáneo torácico anterior derecho con extremo distal en vena cava superior.
IMPRESIÓN: Estudio sin evidencias de diseminación secundaria. Enfermedad pulmonar difusa fibrosa sin cambios significativos respecto a estudio previo. Aumento de calibre de la arteria pulmonar. Linfonodos mediastínicos derechos de leve mayor tamaño, inespecíficos. Ateromatosis aórtica.